DESCRIPCIÓN DE HALLAZGOS:
Árbol traqueo-bronquial principal permeable. Pulmones adecuadamente insuflados, que muestra áreas difusas de atenuación en mosaico y atrapamiento aéreo en las adquisiciones espirativas. Nódulos calcificados paracisural del segmento superior del LID y en el segmento basal posterior del LII, que miden 2 mm, benignos. Nódulo subsólido paracisural del segmento posterior del LSD de 3 mm, de aspecto indeterminado. Múltiples linfonodos paratraqueales inferiores, hiliares derechos, subcarinales y paraaórticos de hasta 8 mm. Corazón aumentado de tamaño, engrosamiento de los velos mitrales. Derrame pericárdico de leve cuantía. Grandes vasos mediastínicos de trayecto y calibre normales, permeables. Ateromatosis calcificada de arterias aorta y coronarias. No se observa derrame pleural. Leves cambios degenerativos de la columna dorsal.

IMPRESIÓN:
Atenuación pulmonar en mosaico y atrapamiento aéreo, sugiere compromiso de tipo obliterativo de via aerea pequeña. Nódulo pulmonar de aspecto indeterminado. Cardiomegalia, leve derrame pericardico, signos de valvulopatia mitral. Ateromatosis calcificada aortocoronaria.